INFORME DE TC DE TÓRAX
HALLAZGOS: Insuflación pulmonar adecuada. Pequeño nódulo de 3 mm de diámetro en el segmento apical del lóbulo superior derecho. No se observan focos de condensación. El árbol traqueobronquial principal se observa permeable. No se observan linfonodos mediastínicos aumentados de tamaño. Grandes vasos mediastínicos sin alteraciones, salvo algunas placas calcificadas aisladas en las paredes aórticas. Cámaras cardiacas de tamaño normal.
IMPRESIÓN: Pequeño nódulo de naturaleza indeterminada en el lóbulo superior derecho.